Tomografía computada de tórax
Hallazgos: Nódulos pulmonares calcificados de aspecto benigno. Nódulo adosado a la superficie pleural de 4 mm de diámetro en el segmento lateral del lóbulo medio. Banda atelectásica en el lóbulo medio. Bandas atelectásicas en el lóbulo inferior derecho. No se observa derrame pleural. El árbol traqueo bronquial principal se observa permeable. No se observa linfonodos mediastínicos aumentados de tamaño. Calcificaciones parietales aórticas. Finas imágenes lineales de aspecto residual en el lóbulo superior izquierdo, segmento ápico posterior.